TC de tórax
Hallazgos: Remanente tímico de predominio adiposo normal, sin hiperplasia ni masas. Árbol tráqueo-bronquial principal permeable. Grandes vasos mediastínicos de trayecto y calibre normal. Pulmones bien insuflados, sin sombras de condensación ni nódulos. No se observa derrame pleural. Linfonodos mediastínicos de tamaño normal Corazón de tamaño normal.
Impresión diagnóstica: Examen sin hallazgos patológicos.